TC DE TÓRAX
DESCRIPCIÓN DE HALLAZGOS: Árbol traqueobronquial principal permeable. Enfisema centrolobulillar leve. Pequeña atelectasia parcial de los segmentos basales del LII asociado a ascenso diafragmático ipsilateral, sin cambios respecto a examen anterior. Derrame pleural marginal izquierdo, de similares características que examen previo. Grandes vasos mediastínicos de calibre y trayecto normales. Corazón de tamaño normal. No se observan linfonodos mediastínicos aumentados de tamaño. Reservorio de quimioterapia y catéter venoso central, sin cambios. Esqueleto torácico sin lesiones óseas traumáticas ni destructivas. Sonda enteral avanzada hacia abdomen.
IMPRESIÓN: Examen sin cambios signitificativos respecto a examen previo. Enfisema pulmonar leve. Derrame pleural marginal izquierdo. Atelectasia parcial y condensación basal izquierda asociada a ascenso del hemidiafragma ipsilateral.